TC de tórax

HALLAZGOS: Adecuada representacion del tronco de la arteria pulmonar y sus ramas. Arteria pulmonar aumentada de tamaño, midiendo a nivel del tronco 32 mm. Trombos parietales, en ambas ramas principales, extendidos a la emergencia de arteria interlobar inferior a derecha, con oclusion de rama del LM y ocupación subtotal del lumen de la lobar inferior. A izquierda ocupa la emergencia de la rama lobar lingular, y se extiende a la segmentaria lingular superior. Ventrículo derecho dilatado e hipertrofico, su pared mide 6 mm. hay un trombo apical de 2 cm. en el VD. Reflujo del contraste a las venas hepaticas. Dilatacion de la aurícula derecha. Relación de diámetro VD/VI de 1.3. Clips quirúrgicos en arterias coronarias. Aorta torácica con placas de ateroma, algunas de ellas calcificadas. Árbol tráqueo-bronquial principal permeable. Pequeño formación polipoídea de 4.4 mm de diámetro mayor, ubicada en la pared posterior de la laringe inmediatamente por debajo del cartílago cricoides. Pulmones bien insuflados, con aumento bilateral de la densidad con patrón de mosaico de perfusión difuso, caracterizado por áreas bien delimitadas de opacidad en vidrio esmerilado siguiendo el trayecto de vasos pulmonares hiperémicos, sobre un fondo de parénquima pulmonar de menor densidad con vasos pulmonares amputados. Opacidad pulmonar de forma espiculada, de base pleural, que retrae la cisura mayor en segmento apical del lóbulo inferior derecho, asociada a bronquielectasias. Otras imágenes de similares características en el segmento lateral del lóbulo medio, retrayendo la cisura menor, que además se rodea por opacidades en vidrio esmerilado, y en segmentos basales posterior y lateral izquierdo, con áreas de engrosamiento pleural Leve derrame pleural derecho. Linfonodo de 14 mm en ventana aortopulmonar. No se observa otros linfonodos mediastínicos aumentados de tamaño. Elementos de sutura esternales Bazo aumentado de tamaño, con un area hipodensa periferica y multiples calcificaciones.

Impresión:
Signos de hipertensión pulmonar tromboembolica. Hipertrofia y dilatacion del VD, el cual exhibe un trombo apical. Insuficiencia tricuspidea. Multiples opacidades pulmonares perifericas sugerentes de secuelas de infarto. Alteracion de la densidad del bazo, se sugiere estudio dirigido con TAC de abdomen. Cardiopatia coronaria operada.